DESCRIPCIÓN DE HALLAZGOS: Examen técnicamente adecuado, con buena opacificación de la arteria pulmonar y sus ramas. No se observan defectos de llene en el árbol arterial pulmonar compatibles con trombos. Tronco de la arteria pulmonar de 26 mm de diámetro. Cámaras cardiacas de tamaño conservado, con relación VD/VI < 1. Grandes vasos mediastínicos de calibre normal y sin alteraciones. No se observan linfonodos mediastínicos aumentados de tamaño. No se identifica derrame pleural. Pericardio sin alteraciones. Árbol traqueo-bronquial principal permeable. Leve engrosamiento bronquial. Pulmones adecuadamente insuflados, sin imágenes de condensación ni nódulos pulmonares mayores 5 mm de diámetro. Opacidades en vidrio esmerilado parcheado en ambos lóbulos inferiores, superior y lingular de predominio en la zona declive de lóbulos inferiores, donde además es peribroncovascur. Esqueleto torácico sin lesiones.
IMPRESIÓN: Examen sin evidencias de tromboembolismo pulmonar. Pequeñas áreas de esmerilado parcheados bilaterales que comprometen ambos pulmones de predominio en lóbulos inferiores que podrían ser de origen inflamatorio-infeccioso.